Tomografía computada de tórax
Antecedentes clínicos: Tumor periampular en estudio, shock séptico severo recuperado de foco biliar.
Descripción de hallazgos: Vía aérea principal permeable, con engrosamiento difuso de las paredes bronquiales. No se observa focos de condensación ni nódulos pulmonares sospechosos. Atelectasia parcial de los lóbulos inferiores. Derrame pleural bilateral moderado, sin signos de complicación. No se observa neumotórax. Grandes vasos mediastínicos permeables y de calibre conservado. Placas de ateroma parcialmente calcificadas parietales aórticas y de troncos supraaórticos. Corazón de tamaño normal. Calcificaciones coronarias y en el plano valvular aórtico. Leve derrame pericárdico. No se observa adenopatías mediastínicas. Esqueleto torácico sin lesiones infiltrativas.
Impresión diagnóstica: Moderado derrame pleural bilateral. Leve derrame pericárdico. Ateromatosis aortocoronaria.